TC DE TÓRAX
HALLAZGOS: Examen limitado por artefacto de movimiento y respiración de paciente Adecuada opacificación de arteria pulmonar hasta sus ramas secundarias, sin observar defectos endoluminales compatibles con trombos. Tronco de la arteria pulmonar aumentado de calibre, mide a nivel del tronco 4,1 cms. Traquea y bronquios principales permeables, sin defectos endoluminales ni salientes de perfil. Campos pulmonares moderadamente expandidos. Aumento de la densidad del parénquima pulmonar con densidad en vidrio esmerilado compatible con congestión pulmonar. Bronquiectasias apicales derechas. Engrosamiento difuso pleural bilateral, asociado a placas pleurales calcificadas a izquierda. Cavidades cardiacas aumentadas de tamaño en forma difusa No hay derrame pericardico. Ateromatosis coronaria Dilatación de la aorta ascendente de hasta 43 mm de diámetro. Ateromatosis aórtica difusa Linfonodos mediastínicos no mayores de 6 mm Severa ostopenia
IMPRESIÓN: Examen negativo para TEP. Hallazgos compatibles con congestión pulmonar. Placas pleurales calcificadas sugerentes de Asbestosis. Correlacionar con antecedentes Bronquiectasias apicales derechas Severa cardiomegalia Ateromatosis coronaria severa Signos de hipertensión pulmonar. Dilatación de la aorta ascendente y ateromatosis aórtica difusa